TC de tórax
Hallazgos: Árbol traqueo-bronquial principal permeable. Engrosamiento difuso de paredes bronquiales. No se observa focos de condensación. Patrón de atenuación en mosaico pulmonar bilateral y tenue zona de vidrio esmerilado peribroncovascular en el lóbulo superior derecho. Nódulo de 3 mm endobronquial en el segmento anterior de lóbulo superior derecho (imagen 95). Leve enfisema centrolobulillar y paraseptal bilateral. Finas bandas atelectasicas bibasales. No se identifica derrame pleural. Corazón de tamaño aumentado con crecimiento de ambas aurículas, mayor izquierda. Moderado derrame pericárdico. Linfonodo paratraqueal inferior derecho levemente aumentado de tamaño hasta 11 mm. Discreta dilatación de la aorta descendente torácica de hasta 33 mm. El tronco arterial pulmonar mide 30 mm. Extensas placas de ateroma aórticas parcialmente calcificadas, de superficie irregular, también en troncos supraórticos y coronarias. Bocio, con nódulos bilaterales hipodensos que presentan calcificaciones gruesas, destacando un nódulo a derecha que determina mínima compresión y desplazamiento de la tráquea y del esófago hacia la izquierda y que se extiende al mediastino superior. Cambios degenerativos de columna dorsal multisegmentarios.
Impresión: Signos sugerentes de enfermedad de la vía aérea pequeña. Pequeño nódulo pulmonar del lóbulo superior derecho de naturaleza indeterminada. Leve enfisema pulmonar. Cardiomegalia con crecimiento de las aurículas. Moderado derrame pericárdico. Pequeña adenopatía paratraqueal inferior derecha, inespecífica. Leve dilatación del tronco de la arteria pulmonar. Ateromatosis aortocoronaria y mínima dilatación de aorta descendente. Bocio multinodular endotorácico.